Hallazgos: Traquea y bronquios principales permeables, de calibre conservado. Se observan múltiples focos de condensación, asociado a vidrio esmerilado, bilateral y difusos en todos los segmentos pulmonares, predominantemente en el hemitórax derecho. Se observan dos nódulos calcificados en el segmento antero medial del lóbulo inferior izquierdo, que miden hasta 5 mm. No se observa derrame pleural. Grandes vasos de trayecto conservado. La aorta ascendente mide 30 mm y la descendente mide 25 mm. Se identifican calcificaciones parietales en el arco aórtico y aorta descendente como también en las arterias coronarias. El tronco de la arteria pulmonar aumentado de calibre, mide 36 mm. Corazón aumentado de tamaño. Gruesas calcificaciones en el plano de la válvula mitral. Pericardio sin alteraciones. Linfonodos mediastínicos, hiliares y parietales sin alteraciones. Electrodo marcapaso en el VD.
Impresión: Signos compatibles con hemorragia alveolar difusa, considerar etiología sistémica. Calcificaciones parietales aórticas y en arterias coronarias. Cardiomegalia. Signos de hipertensión pulmonar.